Informe de TC de tórax
Hallazgos: Vía aérea principal permeable. No se observa focos de condensación. Pequeño nódulo de 5 mm en el segmento lateral del lóbulo medio (imagen 228). Superficie pleural lisa, sin derrame. Grandes vasos del mediastino permeables y de calibre normal. Corazón de tamaño normal, no se observa derrame pericárdico. Linfonodos mediastínicos de tamaño normal. Escaso tejido tímico en mediastino anterior. No se observan lesiones óseas destructivas en el tórax.
Impresión: Pequeño nódulo pulmonar del lóbulo medio de naturaleza indeterminada.